Informe de TC de tórax

Descripción de hallazgos:
Árbol traqueo-bronquial principal permeable. Pulmones sin imágenes de condensación ni nódulos sospechosos. Pequeño nódulo subsólido de 5 mm en el segmento apical de lóbulo superior derecho (imagen 88). Nódulo de 2 mm en el segmento medial del lóbulo medio, que posiblemente corresponda a impactación mucosa. Superficies pleurales y pericardica sin alteraciones. Corazón de tamaño normal. Grandes vasos mediastínicos de trayecto y calibre conservado. Placas ateromatosas parietales aórticas. Linfonodos mediastínicos prevasculares, paratraqueales superiores bilaterales, subaórticos, periesofágicos, paracardíacos derechos y retrocrurales bilaterales de hasta 13 mm. Esqueleto torácico sin lesiones traumáticas ni infiltrativas evidentes. Nódulos hipodensos tiroideos, el mayor en el lóbulo derecho de 12 mm. Hígado de contornos nodulares y bordes romos, con aumento de tamaño relativo de los lóbulos izquierdo y caudado, asociado a desarrollo de circulación colateral esplenoportal y adenopatías retroperitoneales de hasta 11 mm en el ligamento gastrohepático . Pequeños quistes renales izquierdos. Focos de adelgazamiento del parénquima renal izquierdo de aspecto cicatricial.

Impresión:
Adenopatías mediastínicas. Nódulos tiroideos. Ateromatosis aórtica. Signos de daño hepático crónico asociado hipertensión portal.